Tomografía computada de tórax
Hallazgos: Tráquea y bronquios principales permeables. No han aparecido nódulos pulmonares sospechosos. Nódulo peribronquial de 5 mm en el lóbulo superior derecho (imagen 103) sin variación con respecto a estudios previos. Superficie pleural sin alteraciones . Corazón de tamaño normal. Pericardio fino. Pequeña imagen ovalada de apariencia quística en mediastino anterior adyacente a la aorta ascendente, sin cambios. Grandes vasos mediastínicos de calibre normal. No se identifican linfonodos mediastínicos aumentados de tamaño. No se identifican lesiones de aspecto agresivo en el esqueleto torácico.
Impresión diagnóstica: Sin evidencia de diseminación intratorácica.